Hallazgos: Árbol tráqueo-bronquial principal permeable. Grandes vasos mediastínicos de trayecto y calibre normal. Pulmones bien insuflados, sin imágenes de condensación. Opacidad nodular apical derecha de 8 mm sin cambios. Nódulo en vidrio esmerilado en el lóbulo superior derecho sin variación. Nódulo paracisural izquierdo sin cambios. No han apaecido nuevos nódulos. No se observa derrame pleural. Linfonodos mediastínicos sin variaciones de tamaño. Corazón de tamaño normal.
Impresión: Nódulos pulmonares sin cambios.